Tomografía computada de tórax

Hallazgos:
Vía aérea principal permeable. Atelectasia parcial del lóbulo inferior izquierdo. Derrame pleural izquierdo leve a moderado, de mayor cuantía que en examen previo, con densidad algo mayor que el agua, posiblemente por contenido hemático. No se observa nódulos pulmonares sospechosos. Neumotórax leve izquierdo, no presente en examen previo. Pequeña imagen hipodensa en el lumen de la vena yugular interna derecha. Restantes vasos mediastínicos permeables y de calibre conservado. Corazón de tamaño normal, sin derrame pericárdico. No se observa adenopatías mediastínicas. Aisladas burbujas de gas en el mediastino anterior. No se observa colecciones. Aumento de volumen y densidad de las partes blandas de la pared torácica posterolateral izquierda, con enfisema moderado. Fracturas costales izquierdas descritas en examen previo, con elementos de fijación metálicos del 8º al 11º arcos. Interrupción lineal de 2 mm de espesor del diafragma izquierdo, a la altura de la glándula suprarrenal izquierda.

Impresión:
Leve a moderado derrame pleural izquierdo. Atelectasia parcial del lóbulo inferior izquierdo. Fracturas costales izquierdas, algunas fijadas. Enfisema y hematoma de partes blandas de la pared torácica izquierda. Pequeño trombo en el lumen de la vena yugular interna derecha. Pequeña interrupción del hemidiafragma izquierdo, que puede ser de origen traumático.